TC de tórax

Hallazgos:
Vía aérea principal permeable. Engrosamiento bilateral de las paredes bronquiales. Fenómenos de impactación mucosa a la vía área distal. Enfisema pulmonar paraseptal bilateral leve. Densidades nodulares centrolobulillares y pequeñas áreas nodulares de relleno alveolar en la periferia del segmento posterior del lóbulo superior derecho, lóbulo medio, segmento anterior del lóbulo superior izquierdo, língula y segmento basal anteromedial del lóbulo inferior izquierdo. Tenues opacidades nodulares centrolobulillares en ambos lóbulos superiores, posiblemente en relación a hábito tabáquico. No se observa derrame pleural ni neumotórax. Grandes vasos mediastínicos de calibre conservado. Corazón de tamaño normal. Calcificaciones en arterias coronarias. Linfonodos mediastínicos de tamaño normal. Colelitiasis.

Impresión diagnóstica:
Signos de enfermedad de la vía aérea distal y hallazgos compatibles con extensa bronquiolitis infecciosa. Enfisema pulmonar leve. Ateromatosis cálcica de arterias coronarias. Colelitiasis.